TC de tórax
Hallazgos: Árbol traqueo-bronquial principal permeable. Parénquima pulmonar sin imágenes de condensación ni nódulos sospechosos. Mínimo enfisemas centrolobulillar en lóbulos superiores. Tenues densidades lineales y reticulares periféricas basales, inespecíficas. Corazón de tamaño normal. No se observa derrame pericárdico. Grandes vasos mediastínicos de trayecto y calibre normales No se observan linfonodos mediastínicos aumentados de tamaño. No se observa derrame pleural. Esqueleto torácico sin lesiones óseas destructivas. En el espesor del tejido subcutáneo, sobre el musculo pectoral derecho, se observa reservorio de quimioterapia, con extremo distal de catéter en vena cava superior.
Impresión: Examen sin evidencias de diseminación intratorácica de primario conocido.